Hallazgos: En el territorio vascular pulmonar todos los vasos explorados presentan calibre normal, sin defectos de llene que sugieran tromboembolismo. El tronco de la arteria pulmonar mide 2.6 cm. y la relación ventrículo derecho-ventrículo izquierdo es menor de 1. Linfonodos mediastínicos de tamaño normal. Tráquea y bronquios principales permeables. No se observan focos de condensación ni nódulos pulmonares. Superficies pleurales normales.
Impresión diagnóstica: Examen negativo para tromboembolismo pulmonar.